Tomografía computada de tórax

Hallazgos:
Árbol traqueo-bronquial principal permeable. Pulmones sin imágenes de condensación. Pequeños nódulos pulmonares de los lóbulos superiores de hasta 4 mm, sin cambios respecto a estudios previos. No han parecido nuevos nódulos. Mínimo enfisema pulmonar paraseptal. Superficies pleurales y pericardio sin alteraciones. Corazón de tamaño normal. Grandes vasos mediastínicos de trayecto y calibre normales. Placas hipodensas parcialmente calcificadas en aorta descendente y cayado. No se observa linfonodos mediastínicos aumentados de tamaño. Esqueleto torácico sin lesiones traumáticas ni infiltrativas evidentes.

Impresión diagnóstica:
Pequeños nódulos pulmonares bilaterales, sin cambios. Ateromatosis aórtica. Mínimo enfisema pulmonar.